Descripción de hallazgos:
Engrosamiento difuso de las paredes de la aorta torácica, tronco braquiocefálico, arterias subclavias y carótidas comunes, junto a aumento de la atenuación del tejido adiposo adyacente. Sin embargo, estos hallazgos son de significativa menor severidad y extensión que en estudio previo. En este control, no se observa compromiso de la raíz aórtica ni de la aorta ascendente, persistiendo discretos cambios inflamatorios en el arco y aorta ascendente proximal, así como en el origen de los troncos principales. Los vasos se encuentran permeables. Dilatación del segmento proximal del tronco arterial braquiocefálico, ha aumentado de 14 a 17 mm. Placas de ateroma parcialmente calcificadas en troncos supraaórticos y aorta descendente. Corazón de tamaño normal, pericardio normal. Algunas calcificaciones coronarias. Menor calibre del origen de la arteria coronaria derecha, en este estudio no dirigido. Árbol traqueo-bronquial principal permeable, con secreciones en el lumen de la tráquea. Leve engrosamiento de paredes bronquiales. No se observa focos de condensación. Pequeños nódulos calcificados pulmonares bilaterales, benignos. No se observa nódulos sospechosos. Enfisema centrolobulillar mínimo Nódulos hipodensos tiroideos bilaterales de hasta 8 mm. Pleura sin alteraciones. No se observa linfonodos aumentados de tamaño. Espondilosis dorsal. No se observa lesiones óseas infiltrativas.

Impresión:
Arteritis de grandes vasos, con significativa disminución del compromiso inflamatorio respecto a examen previo. Dilatación del tronco arterial braquiocefálico. Ateromatosis cálcica aortocoronaria y de troncos supraaórticos. Enfisema pulmonar leve. Nódulos tiroideos.